TOMOGRAFÍA COMPUTADA DE TÓRAX
HALLAZGOS: Árbol traqueobronquial principal permeable. Engrosamiento bilateral y difuso de las paredes de los bronquios segmentarios y subsegmentarios, mayor en lóbulos inferiores, asociado a opacidades nodulares peribroncovasculares y centrolobulillares agrupados periféricos, de distribución bilateral, principalmente en los lóbulos superiores, LM y LII. Bandas atelectásicas en el lóbulo medio, língula y lóbulos inferiores. No se observa derrame pleural ni pericárdico. No se identifica adenopatías mediastínicas. Corazón de tamaño normal. Grandes vasos mediastínicos de calibre y trayecto normales. Ateromatosis calcificada aórtica y origen de la carótida común izquierda. Acentuada escoliosis de columna dorsolumbar, de convexidad izquierda. No se observa lesiones óseas torácicas destructivas. Tiroides aumentada de tamaño, lo que determina leve disminución de calibre de la tráquea superior. Hernia hiatal por deslizamiento, con fondo gástrico ascendido al tórax.
IMPRESIÓN: Los hallazgos descritos son sugerentes de compromiso inflamatorio de la vía aérea. Ateromatosis calcificada aórtica. Hernia hiatal. Bocio.